Tomografía computada de tórax

Hallazgos:
Árbol tráqueo-bronquial principal permeable. No se observan imágenes de condensación. Moderado derrame pleural bilateral, asociado a atelectasias segmentarias de lóbulos inferiores. Corazón de tamaño normal. No se observa derrame pericárdico. Grandes vasos mediastínicos de trayecto y calibre normales. Ateromatosis cálcica aórtica y de arterias coronarias. Catéter venoso central yugular derecho, con su extremo en vena cava superior. Linfonodos mediastínicos de tamaño conservado. Pequeña hernia hiatal por deslizamiento, conteniendo parte del fondo gástrico. Esqueleto torácico sin alteraciones significativas.

Impresión:
Moderado derrame pleural bilateral, asociado a atelectasias segmentarias de lóbulos inferiores. Ateromatosis cálcica aórtica y de arterias coronarias. Pequeña hernia hiatal por deslizamiento.